HALLAZGOS:
Examen técnicamente adecuado, con correcta opacificación de arteria pulmonar y sus ramas. No se observan defectos de llenado en el árbol arterial pulmonar. El tronco de la arteria pulmonar mide 26 mm. Corazón de tamaño normal, con normal relación entre VD y VI. No se observa engrosamiento ni derrame pericárdico. Grandes vasos mediastínicos de trayecto y calibre conservados. No se identifican adenopatías hiliares ni mediastínicas. Árbol traqueo-bronquial principal permeable. No se observa focos de condensación ni nódulos mayores de 5 mm. Atelectasias subsegmentarias bibasales. No se observa engrosamiento ni derrame pleural. Esqueleto torácico sin evidencia de lesión ósea traumática ni destructiva.

IMPRESIÓN:
Examen sin evidencia de tromboembolismo pulmonar.